TC de tórax
Hallazgos: Árbol traqueobronquial principal permeable. Grandes vasos mediastínicos de trayecto y calibre normal. Nódulo sólido de 11 mm, de bordes definidos, bilobulado, en el segmento basal lateral del lóbulo inferior izquierdo. En el segmento apical del lóbulo superior derecho se observan al menos seis nódulos, algunos de ellos subpleurales, el mayor de ellos de 5 mm. Nódulo de 3 mm en el segmento apicoposterior del lóbulo superior izquierdo. Numerosos nódulos completamente calcificados bilaterales menores de 3 mm. No se observa derrame pleural. No se observa linfonodos mediastínicos aumentados de tamaño. Corazón de tamaño normal.
Impresión diagnóstica: Nódulos pulmonares de naturaleza indeterminada. El nódulo de 11 mm puede ser estudiado con PET, TC con medio de contraste o punción percutánea. Pequeños nódulos calcificados bilaterales de aspecto benigno.